TC DE TÓRAX

HALLAZGOS:
Vía aérea principal permeable. Engrosamiento de las paredes bronquiales. Atelectasias bibasales. No se observa focos de condensación ni nódulos de carácter sospechoso. Trazas de enfisema pulmonar centrolobulillar. Derrame pleural laminar bilateral. Grandes vasos mediastínicos permeables y de calibre conservado. Placas de ateroma parietales calcificadas aórticas y en el origen de troncos supraaórticos. Venas yugulares internas y subclavias permeables, previo a la confluencia la vena yugular derecha mide 16 mm y la yugular izquierda 15 mm; la vena subclavia derecha tiene un diámetro mínimo de seis milímetros y de la vena subclavia izquierda de 12 mm. Menor calibre de la vena braquiocefálica izquierda, mide 3 mm justo delante del origen de los troncos supraaórticos. Vena cava superior y cayado de la vena ácigos permeables, amplias. Corazón aumentado de tamaño a expensas del VI. No se observa derrame pericárdico. Extensas calcificaciones en arterias coronarias. Signos de revascularización miocárdica. No se observaron adenopatías. Alteración difusa de la densidad ósea, en contexto de nefropatía crónica. Alambres esternotomía continuos. Pequeña costilla cervical izquierda, como variante anatómica. Secuelas de fracturas costales bilaterales. Masa renal izquierda de aproximadamente 52 mm en su eje mayor en el plano axial, parcialmente visible en este estudio, con algunas áreas hiperdensas y alteración de la densidad del tejido adiposo circundante. Leve cantidad de líquido libre peritoneal. Lesión focal hipodensa esplénica de 15 mm.

IMPRESIÓN DIAGNÓSTICA:
Estenosis de venas subclavia derecha y braquiocefálica izquierda, según lo descrito. Ateromatosis aortocoronaria. Dilatación ventricular izquierda. Derrame pleural laminar bilateral. Leve enfisema pulmonar. Masa renal izquierda que se sugiere caracterizar con tomografía computada de abdomen y pelvis.